HALLAZGOS:
Árbol traqueo-bronquial principal permeable. No se observa focos de condensación ni nódulos sospechosos. En segmento apicoposterior se observa micronódulo calcificado de 2 mm de diámetro. Contornos pleurales y mediastínicos conservados. Corazón de tamaño normal. No se observa derrame pericárdico. Grandes vasos mediastínicos de calibre y trayecto conservado. Aorta con calcificaciones parietales. No se observa linfonodos mediastínicos mayores a 10 mm de diámetro. Esqueleto torácico sin lesiones agresivas evidentes. En lóbulo tiroideo derecho se observa nódulo solido de 5 mm de diámetro.

IMPRESIÓN DIAGNÓSTICA:
Nódulo tiroideo derecho. Ateromatosis aórtica. Sin hallazgos patológicos significativos